Informe de TC de tórax

Hallazgos:
Nódulo de 2 mm en el segmento ápico posterior del lóbulo superior izquierdo sin cambios. Nódulo completamente calcificado en el lóbulo inferior derecho. No se observan focos de consolidación pulmonar. Grandes vasos de configuración y calibre conservado. Corazón de tamaño normal. Linfonodos mediastínicos sin alteración. Placas de engrosamiento pleural derecho.

Impresión:
Nódulo pulmonar izquierdo, sin cambios al comparar con estudio anterior. Granuloma calcificado benigno en el lóbulo inferior derecho. Placas de engrosamiento pleural derecho, sin variaciones.